Tomografía computada de tórax

Hallazgos:
Árbol tráqueo-bronquial principal permeable, nódulo endobronquial de 9 mm en el tercio distal del bronquio fuente izquierdo (en estudio previo 7 mm.). Signos de lobectomía media. Persiste el extenso foco de relleno alveolar con disminución de volumen del segmento posterior del LSD y del LID sin cambios significativos respecto a estudio anterior, en su espesor se reconoce lineas de sutura. Se ha mantenido el derrame pleural derecho de leve cuantía. Persisten áreas de enfisema pulmonar centrolobulillar y paraseptal y el nódulo pulmonar en LSI de 5 mm, (imagen 45) sin cambios respecto a examen previo. Tenues opacidades reticulares periféricas pulmonares izquierdas, sin cambios. Grandes vasos mediastínicos de trayecto normal. Con placas ateromatosas calcificadas aórticas y coronarias. El tronco de la arteria pulmonar mide 30mm de diámetro. Corazón de tamaño normal. No se observa linfonodos mediastínicos aumentados de tamaño. Linfonodos hiliares bilaterales, a derecha de hasta 7 mm.

Impresión:
Nódulo endobronquial izquierdo compatible con implante. Foco de condensación retráctil inferior derecho asociado a leve derrame pleural ipsilateral. Nódulo pulmonar estable en LSI. Enfisema pulmonar. Ateromatosis aortocoronaria.